Informe de TC de tórax

Descripción de hallazgos:
Árbol tráqueo-bronquial principal permeable, con discreto engrosamiento de las paredes bronquiales. Grandes vasos mediastínicos de trayecto y calibre normal. Pulmones sin imágenes de condensación ni nódulos mayores de 4 mm. Pleura y pericardio sin alteraciones. Tejido sólido homogéneo en mediastino anterior, que impresiona corresponder al timo. No se observa nódulos en el mediastino anterior. No se observa linfonodos mediastínicos aumentados de tamaño. Algunos linfonodos supraclaviculares bilaterales de hasta 5 mm. Corazón de tamaño normal. No se observan lesiones óseas destructivas.

Impresión:
Sin imágenes sugerentes de timoma en este estudio no contrastado. De persistir duda diagnóstica se sugiere complementar estudio con RM de tórax para diferenciar eventual presencia de tejido neoplásico del tejido tímico normal, dada la edad de la paciente.